INFORME DE TC DE TÓRAX

DESCRIPCIÓN DE HALLAZGOS:
Árbol traqueobronquial principal permeable. Foco de condensación en el segmento posterior del lóbulo superior derecho, contacta la cisura mayor, a la que retrae levemente, presenta márgenes netos y se acompaña de otros pequeños focos de relleno alveolar parcheados peribronquiolares en el mismo lóbulo. Tres nódulos en vidrio esmerilado en los segmentos basal lateral, basal posterior y superior del lóbulo inferior derecho de 10, 8 y 7 mm, respectivamente (Serie 2, Imágenes 189, 192 y 141). Dos nódulos sólidos de 3 mm en segmento apicoposterior del lóbulo superior y de 10 mm en el segmento basal lateral del lóbulo inferior a izquierda (Serie 2, Imágenes 110 y 231, respectivamente). Nódulo sólido calcificado de 8 mm del segmento apicoposterior (Serie 2, Imagen 73), benigno. Bandas parenquimatosas gruesas subpleurales bilaterales, algunas arciformes, otras paralelas a la superficie pleural, sin panal, con aisladas bronquiolectasias por tracción en lóbulo medio y língula. Trazas de enfisema centrolobulillar. Placas pleurales bilaterales calcificadas, comprometiendo la superficie diafragmática y mediastínica. Dispositivo de conducción cardíaca con extremo de electrodos en ventrículo derecho. Corazón aumentado de tamaño a expensas del ventrículo derecho. Grandes vasos mediastínicos de trayecto y calibre normal. Placas de ateroma calcificadas de la aorta y de las arterias coronarias. Linfonodo retrotraqueal de 10 mm. Algunos linfonodos axilares derechos discretamente aumentados de tamaño. Cambios degenerativos de la columna vertebral, con acuñamiento de L1. Fracturas antiguas de los arcos tales bilaterales. Acentuados cambios degenerativos glenohumerales. Gran hernia diafragmática con fondo de parte del cuerpo gástrico ascendido al tórax.

IMPRESIÓN:
Hallazgos compatibles con enfermedad pleuropulmonar relacionada a asbesto. Condensación de aspecto crónico del lóbulo superior derecho, pudiera estar en contexto de enfermedad de base o ser de origen neoplásico. Enfisema pulmonar. Nódulos pulmonares bilaterales, de naturaleza indeterminada. Ateromatosis aórtica coronaria. Hernia hiatal. Aplastamiento vertebral lumbar.